Informe de TC de tórax
Hallazgos: Vía aérea central permeable. Parénquima pulmonar adecuadamente insuflados, sin imágenes de condensación. Corazón y vasos mediastínicos de calibre y trayecto normal, no observo adenopatías. Superficies pleurales, pericardio sin alteraciones. No observo lesiones óseas destructivas.
Impresión diagnóstica: Sin evidencia de diseminación torácica.